Tomografía computada de tórax
Descripción de hallazgos: Examen limitado técnicamente por importante artefacto de movimiento. En estas condiciones: Árbol traqueo-bronquial principal permeable. Pulmones hipoinsuflados por adquisición tomada en espiración. Opacidades parcheadas difusas en vidrio esmerilado posiblemente en el contexto de hipoinsuflación. No se identifican imágenes de condensación ni nódulos mayores de 6 mm. Superficies pleurales y pericardio sin alteraciones. Corazón de tamaño impresiona en limite alto de la normalidad. Grandes vasos mediastínicos de trayecto y calibre normales. No se observan linfonodos mediastínicos aumentados de tamaño. Esqueleto torácico sin lesiones.
Impresión: Examen técnicamente limitado por importante artefacto de movimiento y adquisición realizada en espiración. En estas condiciones no se identifican hallazgos de significado patológico.